ANTECEDENTES: Disnea. Obs enfermedad pulmonar intersticial.
HALLAZGOS: Tráquea y bronquios permeables. Ascenso del hemidiafragma derecho. Banda atelectásicas basales bilaterales. No se observan focos de condensación ni signos de enfermedad pulmonar intersticial. Superficies pleurales normales. Leve aumento calibre la aorta ascendente, mide 41 mm. Placas de ateroma en la pared aórtica. Aumento calibre de la arteria pulmonar, mide 35 mm. Corazón de tamaño normal. Gran hernia hiatal con el estómago, asas de colon y tejido adiposo en su interior. Pectus excavatum. No se observan lesiones óseas destructivas o infiltrativas. Prótesis humeral izquierda.
IMPRESIÓN: Sin hallazgos sugerentes de una enfermedad pulmonar intersticial. Ascenso del hemidiafragma derecho que puede corresponder a una paresia o parálisis frénica. Gran hernia hiatal. Atelectasias basales bilaterales. Aumento de calibre de la arteria pulmonar que puede estar en contexto de hipertensión pulmonar. Aterosclerosis aórtica y coronaria.